Tomografía computada de tórax

Hallazgos:
Árbol traqueo-bronquial principal permeable. No se observan focos de condensación. Nódulo pulmonar sólido en el segmento basal posterior de LII (imagen 221), no presenta variaciones en tamaño y morfología. No han aparecido nuevos nódulos pulmonares. Finas bandas atelectásicas basales derechas, sin cambios. No se observa derrame pleural ni engrosamientos pleurales. Grandes vasos mediastínicos de trayecto y calibre habitual. Ateromatosis mixta aórtica. Corazón de tamaño normal.Pericardio fino, sin derrame. No se observan adenopatías en el mediastino. Pequeña hernia de bochdalek izquierda sin variación. Hernia hiatal. Esqueleto óseo torácico sin lesiones de aspecto agresivo. Cambios degenerativos en cuerpos vertebrales dorsales.

Impresión:
Nódulo pulmonar del LII, sin cambios. Resto del estudio no presenta nuevos hallazgos.